TC de tórax
Hallazgos: Examen limitado por artefacto de movimiento respiratorio. Árbol traqueo-bronquial principal permeable, con tubo de ventilación traqueal bien situado. Foco de condensación y relleno alveolar en lóbulo inferior derecho. Extenso enfisema centrolobulillar difuso bilateral. No se observan nódulos mayor de 5 mm. No se observa engrosamiento ni derrame pleural. Corazón de tamaño normal. No se observa engrosamiento ni derrame pericárdico. Grandes vasos mediastínicos trayecto y calibre conservados. Ateromatosis calcificada aorto-coronaria y en troncos supraaórticos. No se identifican adenopatías hiliares ni mediastínicas. Acuñamiento vertebral anterior de T7, T11 y T12. Cambios degenerativos de la columna dorsolumbar. Calcificación vesicular intraluminal que puede corresponder a un cálculo.
Impresión: Foco de condensación y relleno alveolar en el lóbulo inferior derecho, probablemente inflamatorio-infeccioso. Extenso enfisema centrolobulillar. Ateromatosis calcificada aorto-coronaria y en troncos supraaórticos. Acuñamiento vertebral anterior de T7, T11 y T12.